Informe de TC de tórax

Descripción de hallazgos:
Árbol tráqueo bronquial principal permeable. No se observa foco de condensación. Pequeño nódulo pulmonar en el lóbulo superior izquierdo de 3 mm. No se visualiza derrame pleural ni neumotórax. Grandes vasos mediastínicos de trayecto y calibre normales. Algunas placas de ateroma parietales aórticas y en troncos supraaórticos. Cavidades cardíacas de tamaño normal. No se observa derrame pericárdico. No se observan linfonodos mediastínicas ni hiliares aumentados de tamaño.

Impresión diagnóstica:
Pequeño nódulopulmonar izquierdo de naturaleza indeterminada. Ateromatosis aórtica leve.